Descripción de hallazgos: Árbol tráqueo-bronquial principal permeable. Grandes vasos mediastínicos de trayecto y calibre normales. Calcificaciones parietales aòrticas. Pulmones bien insuflados, sin sombras de condensación . Dos nódulos de bordes netos y de 6 mm de diámetro , uno en segmento lateral de lóbulo medio y el otro en segmento anterior del lóbulo superior derecho. No se observa derrame pleural. No se observa linfonodos mediastínicos aumentados de tamaño. Corazón de tamaño normal. Barras de fijación y tornillos transpediculares en columna dorsal.
Impresión diagnóstica: Pequeños nódulos pulmonares derechos de aparición reciente. Involución completa de derrame pleural.